Hallazgos: Arbol tráquea bronquial principal permeable. Masa sólida peribroncovascular de 38 mm. de diámetro máximo a nivel del segmento anterior derecho que contacta superficie pleural de bordes espiculados asociado con algunas áreas de vidrio esmerilado a su alrededor. Nódulo sólido de bordes espiculados de 17 mm., asociado a fenómenos atelectásicos subsegmentarios y bronco-estenosis, han disminuido de tamaño respecto a control previo. Los diminutos nódulos bilaterales de predominio subpleural han disminuido de tamaño y de densidad. Grandes vasos mediastínicos de trayecto y calibre normal. No observo linfonodos mediastínicos ni hiliares aumentados de tamaño. Corazón de tamaño normal. Superficies pleurales y pericárdicas sin alteraciones. No observo derrame pleural. Lesiones escleróticas en vértebras dorsales T4, T5 y T12, y costales, mas evidentes que en estudio previo. Nódulo de aspecto quístico a nivel del lóbulo tiroídeo izquierdo.
Impresión diagnóstica: Masas pulmonares espiculadas en ambos lóbulos superiores que han disminuido de tamaño. Patrón micronular pulmonar de menor magnitud que en estudio previo. Lesiones escleróticas oseas, más evidentes que en estudio previo lo que podría indicar fenómenos reparativos en implantes. Nódulo tiroídeo izquierdo.